TOMOGRAFÍA COMPUTADA DE TÓRAX
ANTECEDENTES CLÍNICOS: Tumor neuroendocrino. Se cuenta con estudios previos para comparar, el último de enero de 2017.
HALLAZGOS: Tráquea y bronquios permeables. No se observan focos de condensación. No se observan nódulos pulmonares en este control. Bandas atelectásicas subsegmentarias basales derechas y ascenso del hemidiafragma de este mismo lado. No se observa derrame pleural. Aorta torácica y arteria pulmonar de calibre conservado. Corazón de tamaño normal. Adenopatía paraaórtica sin variaciones. Estructura ósea sin lesiones destructivas o infiltrativas.
IMPRESIÓN DIAGNÓSTICA: Resolución de los nódulos pulmonares visibles previamente. Adenopatía paraaórtica sin cambios.